Tomografía computada de tórax

Hallazgos:
Examen técnicamente limitado por artefactos de movimiento del paciente. Buena opacificación de la arteria pulmonar y sus ramas. No se observan defectos de llene en el árbol arterial pulmonar compatibles con trombos. Tronco de la arteria pulmonar de 23 mm de diámetro. Cámaras cardiacas de tamaño conservado, con relación VD/VI < 1. Grandes vasos mediastínicos sin alteraciones. No se observan linfonodos mediastínicos aumentados de tamaño. Leve derrame pleural laminar izquierdo. Superficie pericardica sin alteraciones. Árbol traqueo-bronquial principal permeable. Divertículo traqueal y en el origen del bronquio fuente izquierdo, sin signos de complicación. Pulmones adecuadamente insuflados, sin imágenes de condensación ni nódulos. Esqueleto torácico sin lesiones traumáticas ni infiltrativas evidentes. Leve enfisema de las partes blandas del celular subcutáneo profundo de la pared abdominal ,sin colecciones.

Impresión:
Examen sin evidencias de tromboembolismo pulmonar. Mínimo derrame pleural izquierdo.